Hallazgos: Árbol traqueobronquial principal permeable. Enfisema pulmonar leve. opacidad hipo ventilatoria basal posterior bilateral. Tenues opacidades centrolobulillares en lóbulos superiores compatible con bronquiolitis celular. No observo nódulos pulmonares sospechosos. Corazón y vasos mediastínicos de calibre y trayecto normal, calcificación leve de las arterias coronarias. No observo adenopatías mediastínicas.
Impresión: Bronquiolitis respiratoria asociada a leve enfisema, entidades vinculadas al hábito tabáquico. Leve ateromatosis aortocoronaria.